Antecedentes:
Síndrome febril sin foco, cáncer de recto con metástasis hepáticas, neumonía por atípicos tratada hace 1 mes, derrame agudo. No se cuenta con exámenes previos.

Hallazgos:
Vía aérea principal permeable. Engrosamiento septal liso pulmonar bilateral de predominio central, que compromete todos los lóbulos pulmonares, asociado a algunas opacidades en vidrio esmerilado y leve de relleno alveolar. También está aumentado de grosor del intersticio peribroncovascular, en los hilios determina leve disminución de calibre de los bronquios fuentes y de las estructuras vasculares. No se observa nódulos pulmonares sospechosos. Leve derrame pleural derecho y laminar izquierdo. Grandes vasos mediastínicos permeables y de calibre conservado. Corazón de tamaño normal. Escasa cantidad de líquido pericárdico. No se observa adenopatías mediastínicas. Imagen nodular con densidad partes blandas y de bordes irregulares en la región axilar izquierda, de aproximadamente 31 x 22 mm, asociada aumento de densidad tejido adiposo circundante. Nódulo con densidad tejido adiposo bien delimitado, con una fina cápsula, ubicado en el tejido adiposo subcutáneo de la pared torácica anterolateral izquierda inferior, de 13,4 cm. Lesiones líticas y escleróticas de cuerpos vertebrales dorsales medios e inferiores. Incurvación escoliótica de columna dorsal de convexidad derecha.

Impresión:
Patrón intersticial pulmonar bilateral, que puede corresponder a edema o ser de origen infeccioso. Leve derrame pleural bilateral. Compromiso mixto vertebral dorsal, de aspecto secundario. Nódulo de partes blandas axilar izquierdo, de naturaleza indeterminada. Nódulo de estirpe lipomatosa de la pared torácica anterolateral izquierda, posiblemente lipoma.